Informe de TC de tórax

Hallazgos:
Tubo endotraqueal con su extremo distal a 1.5 cm de la carina Via venosa central yugular derecha con su extremo distal en vena cava superior, Traque y bronquios principales permeables Aorta y vasos supraaorticos de calibre conservado y permeables Tronco de arteria pulmonar de hasta 31 mm de diámetro. Indice VD/VI mayor a 1 Defecto de llene en la rama del segmento basal lateral y subsegmentaria basal posterior derecho sugerente de trombo asociado a foco de relleno alveolar triangular de base pleural en el segmento basal lateral derecho. Focos de condensación en ambos lóbulos inferiores con disminución de volumen y broncograma aereo Leve derrame pleural bibasal

Impresión:
Hallazgos sugerentes de tromboembolismo pulmonar de la rama segmentaria basal lateral y subsegmentaria basal posterior derecha asociado a condensación de base pleural que pudiera corresponder a un foco de hemorragia alveolar o infarto. De estimarse clínicamente necesario se sugiere complementar con Angio TC Signos de hipertensión pulmonar con sobrecarga de ventrículo derecho Condensaciones atelectásicas bibasales Leve derrame pleural bibasal